Hallazgos: Examen técnicamente adecuado, con buena opacificación de la arteria pulmonar y sus ramas. No se observan defectos de llene en el árbol arterial pulmonar compatibles con trombos. Tronco de la arteria pulmonar de 25 mm de diámetro. Cámaras cardiacas de tamaño conservado, con relación VD/VI < 1. Grandes vasos mediastínicos sin alteraciones. Linfonodos peribronquiales bilaterales, el mayor a derecha mide 10 mm. Superficies pleurales y pericardio sin alteraciones. Árbol traquebronquial principal permeable. Atelectasias bilaterales en la porción declive de ambos lóbulos inferiores. No se observan nódulos pulmonares sospechosos. Esqueleto torácico sin lesiones.
Impresión: Examen sin evidencias de tromboembolismo pulmonar. Atelectasias subsegmentarias en la porción declive de ambos lóbulos inferior. Adenopatías peribronquiales bilaterales.